Tomografía computada de tórax
Hallazgos: Tabaquismo crónico activo, bronquitis aguda. No se cuenta con tomografías previas. Hallazgos. Vía aérea principal permeable. No se observa focos de condensación. Opacidades centrolobulillares en vidrio esmerilado confluentes en el segmento posterior del lóbulo superior derecho y, en menor medida, en el segmento superior del lóbulo inferior derecho y en la periferia de los restantes segmentos del pulmón derecho. Leve enfisema paraseptal. No se observa derrame pleural. Grandes vasos mediastínicos de calibre normal. Calcificaciones parietales en la aorta. Corazón de tamaño normal. Calcificaciones coronarias, no se observa derrame pericárdico. No se identifica linfonodos mayores de 10 mm ni lesiones óseas de carácter destructivo.
Impresión: Focos de vidrio esmerilado del pulmón derecho, mayores en el lóbulo superior, de aspecto inflamatorio - infeccioso. Ateromatosis aortocoronaria. Enfisema pulmonar.